INFORME DE TC DE TÓRAX

DESCRIPCIÓN DE HALLAZGOS:
Árbol traqueo-bronquial principal permeable. Pulmones adecuadamente insuflados, sin imágenes de condensación. Superficies pleurales sin alteraciones. Leve derrame pericárdico de distribución anterior. Corazón de tamaño normal. Grandes vasos mediastínicos de trayecto y calibre normales. No se observan linfonodos mediastínicos aumentados de tamaño. Esqueleto torácico sin lesiones traumáticas ni infiltrativas evidentes. En imagen del abdomen superior destaca disminución de la densidad del hígado.

IMPRESIÓN DIAGNÓSTICA:
Esteatosis hepática difusa. Leve derrame pericárdico.